Descripción de hallazgos:
Vía aérea principal permeable. Engrosamiento bilateral de las paredes bronquiales. No se observa focos de condensación ni nódulos pulmonares sospechosos. Tenue patrón de atenuación en mosaico pulmonar bilateral, sin signos de atrapamiento aéreo significativo en adquisiciones en espiración. No se observa derrame pleural. Grandes vasos mediastínicos de trayecto y calibre conservados. Corazón de tamaño normal. Linfonodos mediastínicos de tamaño normal. Esqueleto torácico sin lesiones destructivas.

Impresión:
Examen sin hallazgos de significado patológico específico.